Hallazgos: Tráquea y bronquios permeables. Lesión focos de condensación o nódulos sospechosos. Pleura normal. Aorta de trayecto y calibre conservado. Placas de ateroma parietales. Arteria pulmonar de calibre normal. Corazón normal. Catéter venoso en vena cava superior. Linfonodos hiliares y mediastínicos de tamaño normal. Leve engrosamiento parietal del esófago. Pequeña hernia hiatal. Cambios degenerativos de columna dorsal. Nódulo cutáneo posterior izquierdo sin cambios. Pequeños nódulos tiroideos.
Impresión: Sin evidencia de diseminación torácica.